Hallazgos:
Vía aérea principal permeable. No se observa focos de condensación. Leve enfisema paraseptal y centrolobulillar bilateral, de predominio en los lóbulos superiores. Fenómenos atelectásicos en los lóbulos inferiores. No se observa derrame pleural. Grandes vasos mediastínicos de calibre normal. Linfonodos mediastínicos de tamaño normal.

Impresión:
Examen sin evidencias de diseminación intratorácica de enfermedad de base. Enfisema pulmonar leve.